TC DE TÓRAX

HALLAZGOS:
Árbol traqueo-bronquial principal permeable. Ha aumentado el derrame pleural izquierdo, actualmente es de moderada cuantía, sin realce de las hojas pleurales, con componente intracisural. Atelectasia subtotal, con bronquios permeables, del lóbulo inferior izquierdo. No se observa derrame pericárdico. Corazón de tamaño normal. Vía venosa subclavia derecha con extremo distal en aurícula derecha. Linfonodos de hasta 8 mm en ubicación yugular baja izquierda.

IMPRESIÓN:
Incremento del derrame pleural izquierdo, que presenta componente intracisural. Atelectasia del lóbulo inferior izquierdo.